INFORME DE TC DE TÓRAX
HALLAZGOS: Árbol tráqueo-bronquial principal permeable. Defectos de llene y dilatación que comprometen las ramas para el segmento basal posterior del lóbulo inferior derecho y el origen de la rama para el lóbulo superior derecho, extendiéndose a las ramas para los segmentos anterior y posterior, compatible con trombos. Arteria pulmonar mide 27 mm en el tronco. Foco de condensación periférico de base pleural con halo en vidrio esmerilado en el segmento basal posterior del lóbulo inferior derecho. Pequeña condensación basal izquierda de aspecto atelectásico. Derrame pleural laminar derecho. Aorta permeable y de calibre normal, con placas de ateroma parietales y en troncos supraaórticos. No se observa linfonodos mediastínicos aumentados de tamaño. Corazón de tamaño conservado, con relación VD/VI menor de 1. Leve derrame pericárdico. Severa ascitis.
IMPRESIÓN DIAGNÓSTICA: Tromboembolismo pulmonar segmentario derecho sin signos de sobrecarga ventricular. Foco de condensación basal posterior derecho que, por sus características, puede corresponder a infarto pulmonar o hemorragia. Derrame pleural laminar derecho. Leve derrame pericárdico. Ascitis severa. Ateromatosis cálcica aórtica y de ramas supraaórticas.